TC de tórax
Descripción de hallazgos: Árbol tráqueo-bronquial principal permeable. Aorta de calibre normal, con placas calcificadas en sus paredes. El tronco arterial braquiocefálico derecho se observa alongado y de trayecto tortuoso. Es responsable del ensanchamiento mediastínico visible en radiografía simple. Discreta dilatación del tronco de la arteria pulmonar (3,3 cm ; VN: 2,8 cm). No se observa dilatación de las arterias bronquiales. Linfonodo paratraqueal inferior derecho discretamente aumentado de tamaño (13 mm) Pulmones bien insuflados, sin sombras de condensación ni nódulos. No se observa derrame pleural. Camaras cardiacas de tamaño normal. Pequena hernia diafragmatica posterior derecha, con contenido adiposo.
Impresión: El ensanchamiento mediastínico visible en la radiografia corresponde al tronco arterial braquiocefalico tortuoso. Dilatación del tronco de la arteria pulmonar, lo que puede traducir hipertensión pulmonar. Adenopatia mediastinica. Hernia de Bochdalek